INFORME DE TC DE TÓRAX

HALLAZGOS:
Estudio realizado en tomógrafo computado de 128 canales, con gatillado electrocardiográfico en aorta torácica, y adquisición en fase angiográfica. Se obtienen imágenes de calidad diagnóstica. Grado de calcificación: Válvula aortica presenta rafe entre los velos derecho e izquierdo, funcionalmente bicúspide, con calcificación moderada del anillo identificando al menos dos de mayor grosor que protruyen hacia el lumen en 5 y 6 mm. AORTA TORACICA Aorta torácica: Escasas placas calcificadas en aorta ascendente distal. Mediciones de raíz aortica Diámetro máx. 35,5 mm Diámetro min. 28,7 mm Área de anillo 8,09 cm 2 Perímetro: 8,43 cm Raíz aortica y aorta ascendente Senos de Valsalva 38,1 mm Diámetro min unión sino-tubular 31,5 mm Diámetro máximo aorta ascendente 36,0 mm Tronco coronario izq-anillo: 16,2 mm Coronaria derecha -anillo : 11,3 mm Proyección de trabajo LAO: 3° ; CAUD: 4 ° ACCESOS ILIACOS DERECHO IZQUIERDO Diam min Calcio Tortuosidad Diam min Calcio Tortuosidad Ostium iliaca común 11 mm No 11 mm No Iliaca común 8,6 mm No leve 9,4 mm No leve Iliaca externa 9,1 mm No No 8,5 mm No No Femoral común 7,9 mm No No 7,4 mm No No VASOS SUPRA-AORTICOS: Ambas arteria subclavias se observan permeables, de calibre y trayecto normales. Vasos coronarios: El origen de las arterias coronarias es normal, con dominancia derecha, no identificando placas significativas en origen de los troncos. Aorta abdominal: Diâmetro máximo 25 mm Diâmetro mínimo 18 mm No se identifican placas ateromatosas significativas. Estenosis de ramas abdominales: no OTROS HALLAZGOS: Signos de hipertrofia ventricular izquierda. El VI en tres cámaras presenta un diámetro de 56 mm y sistólico de 28mm. La pared septal mide hasta 13 mm y la pared lateral 12, 6 mm. Tronco de la arteria pulmonar mide 29 mm. La aurícula izquierda mide 34,4 cm². Pequeños nódulos pulmonares menores de 3 mm. Daño hepático crónico, con signos de hipertensión portal caracterizados por circulación colateral, esplenomegalia y moderada a severa ascitis. Quistes renales bilaterales. Hernia inguinal indirecta derecha, no complicada. Cambios edematosos de la pared abdominal.

IMPRESIÓN:
Moderada esclerosis cálcica valvular aórtica Aorta bicúspide funcional. Hpertrofía ventricular izquierda, con dilatación de cámaras izquierdas. Accesos vasculares iliofemorales de amplitud suficiente. Leve ateromatosis aórtica. Daño hepático crónico con signos de hipertensión portal.